Informe de TC de tórax

Hallazgos:
Vía aérea principal permeable. Nódulos pulmonares bilaterales estables en tamaño respecto a 2013, el mayor de 5 mm en cisura menor. No han aparecido nuevos nódulos. Ha aparecido una zona de vidrio esmerilado en el aspecto medial del segmento basal posterior de LID. Atelectasia subsegmentaria lingular. Superficies pleurales y pericárdicas sin alteraciones. Corazón de tamaño normal. Calcificaciones en pared aortica. Calcificaciones en arterias coronarias. Grandes vasos mediastínicos de calibre y trayectos normales. El tronco de la arteria pulmonar mide 25 mm y la aorta ascendente mide 32 mm. No se observan adenopatías mediastínicas. No se observan alteraciones destructivas de esqueleto torácico.

Impresión diagnóstica:
Nódulos pulmonares estables respecto a examen anterior. Opacidad focal en vidrio esmerilado en lóbulo inferior derecho de naturaleza indeterminada, no evidente en estudio previo, que se sugiere controlar en 3 meses. Ateromatosis aortocoronaria.